Tomografía computada de tórax
Descripción de hallazgos: No se observan defectos de llene en el árbol arterial pulmonar compatibles con trombos. Tronco de la arteria pulmonar de 23 mm de diámetro. Cámaras cardiacas de tamaño conservado, con relación VD/VI < 1. Grandes vasos mediastínicos sin alteraciones. No se observan linfonodos mediastínicos aumentados de tamaño. Pericardio sin alteraciones. Engrosamiento pleural en el aspecto posterior del hemitorax izquierdo. Árbol traqueo-bronquial principal permeable. Opacidades irregulares subpleurales posteriores bilaterales, que pueden corresponder a fen{ómenos hipoventilatorios. No se observan imágenes de condensación ni nódulos. Esqueleto torácico sin lesiones traumáticas ni infiltrativas evidentes.
Impresión diagnóstica: Examen sin evidencias de tromboembolismo pulmonar. Engrosamiento pleural. Opacidades irregulares subpleurales posteriores bilaterales inespecíficas.